INFORME DE TC DE TÓRAX
HALLAZGOS: Artefacto de movimiento respiratorio. Vía aérea principal permeable. Pequeños focos en vidrio esmerilado en el segmento apical de lóbulo superior derecho. Atelectasia completa de los lóbulos inferiores. Derrame pleural bilateral moderado, de menor cuantía que en examen previo. Corazón aumentado de tamaño. No se observa derrame pericárdico. El tronco arterial pulmonar mide 36 mm. Aorta torácica dilatada, con flap de disección que se extiende desde la aorta ascendente distal hasta las arterias ilíacas, descrito en examen previo. Aneurisma sacular dl aspecto lateral del arco aórtico de 23 mm. Calcificaciones parietales aortocoronarias y de troncos supraaórticos. Linfonodos mediastínicos de hasta 14 mm a nivel paratraqueal inferior izquierdo. Tiroides heterogénea. Catéter yugular derecho con extremo distal en vena cava superior. Sonda enteral avanzada a abdomen. Alambres de esternotomía continuos.
IMPRESIÓN DIAGNÓSTICA: Disección aórtica Stanford A. Aneurisma sacular del arco aórtico. Derrame pleural bilateral moderado de menor cuantía. Opacidades en vidrio esmerilado del lóbulo superior derecho, que pueden ser de origen inflamatorio. Adenopatías mediastínicas. Dilatación del tronco arterial pulmonar. Ateromatosis aortocoronaria.